TC de tórax
Hallazgos: Tráquea y bronquios principales permeables. No se identifican imágenes de condensación. Pequeños nódulos pulmonares sólidos de 3 mm en segmento anterior del lóbulo superior derecho (imagen 117) y en segmento basal posterior derecho (imagen 200) y uno subpleural de 4 mm en segmento basal posterior del lóbulo inferior izquierdo (imagen 282). Nódulo paracisural izquierdo de 4 mm (imagen 119) de morfología triangular, con el aspecto un linfonodo intra pulmonar. Grandes vasos mediastínicos de calibre y trayecto conservados. Escasas placas hipodensas en aorta torácica. No se observa derrame pleural. Pequeño defecto de fusión en el aspecto posteromedial del hemidiafragma izquierdo. Pericardio sin alteraciones. Corazón de tamaño normal. No se identifican linfonodos mediastínicos aumentados de tamaño. Disminución difusa de la densidad ósea. Esqueleto torácico sin lesiones de aspecto infiltrativo ni destructivas evidentes.
Impresión: Pequeño nódulos pulmonares bilaterales, de naturaleza indeterminada. Ateromatosis aórtica.